Descripción de hallazgos: Árbol tráqueo-bronquial principal permeable. Grandes vasos mediastínicos de trayecto y calibre normal. No se observan imágenes de condensación ni nódulos. Escaso enfisema paraseptal. En aspecto posterior del tercio medio del hemitórax izquierdo, se identifica masa, de bordes definidos, de base pleural, que mide 10.3 x 8 x 11.7 cm, con pequeñas calcificaciones, que realza con la administración de medio de contraste. El parénquima pulmonar adyacente impresiona rechazado por esta masa. En el espacio extrapleural se observa vasos aumentados en numero y calibre. No se observa signos de invasión de la pared toracica. No se observa derrame pleural. No se observa linfonodos mediastínicos aumentados de tamaño. Corazón de tamaño normal. Leve engrosamiento parietal del tercio medio del esófago. Nódulo tiroideo izquierdo de aproximadamente 3 mm.
Impresión: Masa en hemitórax izquierdo, que impresiona de origen pleural, pudiendo corresponder a tumor fibroso pleural. Engrosamiento parietal esofágico, que se sugiere estudiar dirigidamente con endoscopía digestiva alta. Nódulo tiroideo izquierdo, que se sugiere evaluar con ecografía tiroidea.